Tomografía computada de tórax
Descripción de hallazgos: Tráquea y bronquios principales permeables. Aumento significativo del enfisema paraseptal bilateral, actualmente sustancial. Mayores signos de fibrosis caracterizados por extensas áreas de engrosamiento reticular, quistes subpleurales y bronquiectasias por tracción bilaterales, mayores a derecha. Áreas de rellenoen bronquiectasias y quistes subpleurales en lóbulo superior y lóbulo inferior derechos, sugerente de exacerbación. Patrón en mosaico con áreas en vidrio esmerilado y otras áreas de menor atenuación, que podría estar en contexto de trastorno de perfusión. No identifico derrame pleural ni neumotórax. Persisten los nódulos sólidos en segmento posterior de lóbulo superior derecho (imagen 120) y segmento basal lateral de lóbulo inferior izquierdo (imagen 181), sin cambios significativos. Se identifica un nuevo nódulo sólido en el segmento posterior del LSD (imagen 126) de 5 mm. Corazón de tamaño aumentado. Mínimo derrame pericárdico. Tronco de la arteria pulmonar de 38 mm. Aorta de calibre normal, con ateromatosis calcificada. Persisten las adenopatías mediastínicas e hiliares bilaterales, de mayor tamaño, la adenopatía subcarinal derecha que antes media 16 mm actualmente mide 24 mm. Esqueleto torácico sin lesiones traumáticas ni infiltrativas evidentes.
Impresión diagnóstica: Fibrosis pulmonar con signos sugerentes de exacerbación. Enfisema pulmonar. Nódulo pulmonar del LSD no visible estudio previo. Nódulos en LSD y LII, sin cambios. Adenopatías hiliares y mediastínicas, mayor tamaño. Signos de hipertensión pulmonar. Cardiomegalia. Mínimo derrame pericárdico.